Tomografía computada de tórax
Hallazgos: Árbol traqueo- bronquial principal permeable. No se observa focos de condensación. Fino retículo periférico basal posterior derecho, inespecífico. Nódulo pulmonar de 4 mm adosado a la cisura menor, con aspecto de linfonodo. Pequeño nódulo calcificado de 2 mm basal derecho, benigno. Superficies pleurales y pericardio sin alteraciones. Corazón de tamaño normal. Grandes vasos mediastínicos de trayecto y calibre normales. No se observa linfonodos mediastínicos aumentados de tamaño. Linfonodos axilares bilaterales de hasta 14 mm y retropectorales de 6 mm. Linfonodos paracardíacos derechos de hasta 8 mm. Esqueleto torácico sin lesiones infiltrativas. Nódulo tiroideo derecho hipodenso de 7 mm.
Impresión: Adenopatías axilares y retropectorales bilaterales. Nódulo tiroideo derecho.